TC de tórax

Hallazgos:
Vía aérea principal permeable. Leve engrosamiento de los bronquios. Pequeño nódulo sólido de 3 mm en el segmento apical del lóbulo superior derecho (imagen 37). No se identifica imágenes de condensación. No se reconoce derrame pleural. Grandes vasos mediastínicos de calibre y trayecto conservados. Placas parietales calcificadas en aorta. Corazón de tamaño normal. Leve derrame pericárdico, con espesor de 7 mm. No se identifican adenopatías mediastínicas. Esqueleto torácico sin lesiones traumáticas ni infiltrativas. Tiroides con nódulos bilaterales de hasta 8 mm.

Impresión diagnóstica:
Leve derrame pericárdico. Ateromatosis calcificada aórtica. Nódulos tiroideos bilaterales.